Informe de TC de tórax
Hallazgos: Tráquea y bronquios permeables, de calibre conservado. Signos de enfermedad pulmonar intersticial, caracterizado por opacidades lineales de predominio periférico, mayor en las regiones basales, asociado a aumento de atenuación en vidrio esmerilado en estas mismas zonas y bronquiectasias por tracción. No se observan signos de panalización. En el resto del parénquima se observan áreas de aumento de atenuación en vidrio esmerilado, con escaso reticulado. Patrón de atenuación en mosaico bilateral que se acentúa en la espiración, con aspecto de atrapamiento aéreo. Nódulo de 9 mm en el lóbulo superior derecho (imagen 60). Nódulos de 6 y 3mm en el lóbulo inferior derecho (imagen 83). No se observa derrame pleural. Grandes vasos del mediastino de trayecto y calibre conservado. El tronco de la arteria pulmonar mide 28 mm. Corazón de tamaño normal. Placas de calcio en la pared aórtica. Linfonodos mediastínicos levemente aumentados de tamaño.
Impresión: Enfermedad pulmonar interstiical, con elementos de fibrosis, sin características típicas de neumonia intersticial usual, dada la presencia de atrapamiento aéreo, se sugiere considerar una neumonitis por hipersensibilidad crónica en el diagnostico diferencial. Pequeños nódulos pulmonares de naturaleza indeterminada. Arteriosclerosis aórtica.